TC DE TÓRAX

HALLAZGOS:
Estudio limitado debido a artefactos de movimiento y por hipoinsuflación pulmonar. Árbol traqueo-bronquial principal permeable. Pulmones sin imágenes de condensación. Superficies pleurales y pericardio sin derrame. Corazón de tamaño normal. Grandes vasos mediastínicos de trayecto y calibre normales. Burbuja de aire en relación a la pared de la vena braquicefálica derecha ¿intraluminal? No se observan linfonodos mediastínicos ni axilares aumentados de tamaño. Parrilla costal sin rasgo de fractura evidente.

IMPRESIÓN DIAGNÓSTICA:
Burbuja de aire en relación a la pared de la vena braquicefálica derecha ¿intraluminal? ¿neumomediatino? Se sugiere controlar. Evaluación pulmonar técnicamente limitada.